Tomografía computada de tórax

Descripción de hallazgos:
Se logra adecuada opacificación de arteria pulmonar, ramas principales y lobares no logrando identificar defecto de llene endoluminal sugerente de trombo. Tronco de la arteria pulmonar de calibre normal. Cámaras cardiacas de tamaño normal. Relación VD/VI menor a 1. En parénquima pulmonar se observa nódulo sólido de aproximadamente 4 mm en segmento superior del lóbulo inferior izquierdo. No se observan condensaciones ni otros nódulos. Pequeñas bandas basales izquierdas. No se observan linfonodos mediastínicos aumentados de tamaño. Calcificación del anillo de la válvula mitral. Calcificaciones en territorio de arterias coronarias Tráquea y bronquios fuentes permeables. Grandes vasos mediastínicos de calibre y trayecto conservado.

Impresión diagnóstica:
Examen negativo para TEP actual. Pequeño nódulo pulmonar en lóbulo inferior izquierdo, de aspecto indeterminado